Tomografía computada de tórax
Hallazgos: Examen técnicamente adecuado, con buena opacificación de la arteria pulmonar y sus ramas. Se observa multiples defectos de llene de las arterias pulmonares en forma bilateral. A derecha se aprecia compromiso de las ramas hacia los lóbulos superior y medio y compromiso parcial de la arteria interlobar que se extiende en forma parcial hacia las arterias segmentarias inferiores. A izquierda se aprecia defecto de llene que compromete la arteria para el segmento anterior del lóbulo superior, língula y en forma parcial para los segmentos basales En la periferia del segmento apical derecho, se aprecia una pequeña opacidad de 6 mm, de base pleural y que impresiona corresponder a un foco de infarto pulmonar. Tronco de la arteria pulmonar de 30 mm de diámetro. Cámaras cardiacas aumentadas de tamaño, con relación VD/VI mayor a 1. Leve cantidad de derrame pericardico. Grandes vasos mediastínicos de trayecto conservado. No se observan linfonodos mediastínicos aumentados de tamaño. Superficies pleurales y pericardio sin alteraciones. Árbol traqueo-bronquial principal permeable. Pulmones adecuadamente insuflados, sin imágenes de condensación ni nódulos mayores a 3 mm. Pequeñas bandas atelectásicas subsegmentareias bibasales, mayores a izquierda. Esqueleto torácico sin lesiones. Incidentalmente se aprecia leve cantidad de gas en relación a las partes blandas del sitio de punción, asociado a pequeñas burbujas de gas en el mediastino a izquierda. El hígado en sus porciones visibles impresiona de bordes nodulares, disminuido de tamaño y con aumento de tamaño del lóbulo caudado.
Impresión: Signos de tromboembolismo pulmonar lobar y segmentario bilateral, asociado a pequeña imagen en el lóbulo superior derecho sugerente de infarto pulmonar y a signos de sobrecarga ventricular. Leve cantidad de derrame pericardico Pequeñas bandas atelectásicas subsegmentareias bibasales Incidentalmente se aprecia leve cantidad de gas en relación a las partes blandas del sitio de punción, asociado a pequeñas burbujas de gas en el mediastino a izquierda. Signos sugerentes de daño hepático crónico.